TC DE TÓRAX
DESCRIPCIÓN DE HALLAZGOS: Condensación pulmonar multifocal, con mayor compromiso del lóbulo superior derecho y língula. Derrame pleural de moderada cuantía a derecha con atelectasia pasiva del parénquima pulmonar adyacente. Derrame pleural laminar a izquierda. Arbol traqueo bronquial principal permeable. Estructuras vasculares mediastínicas sin alteraciones. Línea venosa en vena cava superior. Cámaras cardíacas discretamente aumentadas de tamaño. No se observa derrame pericárdico. Sonda enteral avanzada hasta abdomen.
IMPRESIÓN: Imágenes compatibles con neumonia multifocal.